Informe de TC de tórax
Descripción de hallazgos: Examen técnicamente adecuado, con buena opacificación de la arteria pulmonar y sus ramas. No se observa defectos de llene en el árbol arterial pulmonar compatibles con trombos de tipo agudo ni crónico. Tronco de la arteria pulmonar de calibre normal, mide 20 mm de diámetro, sin embargo, las ramas lobares y segmentarias están aumentadas de calibre, con disminución brusca de calibre de las ramas distales. Corazón aumentado de tamaño, a expensas de las aurículas, con relación VD/VI >1. Ateromatosis cálcica de arterias coronarias. No se observa derrame pericárdico. Aorta de calibre normal. Ateromatosis parcialmente calcificada aórtica y de vasos supraaórticos. No se observa linfonodos mediastínicos aumentados de tamaño. Linfonodo hiliar derecho calcificado. Superficies pleurales y pericardio sin alteraciones. Árbol traqueo-bronquial principal permeable, de calibre normal. Patrón de atenuación en mosaico pulmonar bilateral, las áreas hipodensas tiene menor representación vascular. No se observa nódulos de aspecto sospechoso ni focos de condensación. Esqueleto torácico sin lesiones destructivas.
Impresión: Examen sin evidencia de tromboembolismo pulmonar. Algunos signos tomográficos de hipertensión pulmonar. Ateromatosis cálcica aorto-coronaria